TOMOGRAFÍA COMPUTADA DE TÓRAX

HALLAZGOS:
Se obtiene contraste adecuado de la arteria pulmonar y sus ramas. No se observa defectos de llene sugerentes de trombo. Camaras cardiacas de tamaño normal. Relación VD/VI menor a 1. Árbol tráqueo-bronquial principal permeable. Aorta de trayecto y calibre normal. No se observa imágenes de condensación pulmonar ni nódulos. Cambios post actinicos en el lobulo superior derecho. No se observa derrame pleural. No se observa linfonodos mediastínicos aumentados de tamaño.

IMPRESIÓN DIAGNÓSTICA:
Examen negativo para tromboembolismo pulmonar.